Hallazgos: Examen con artefacto de movimiento respiratorio. Árbol traqueo-bronquial principal permeable. Múltiples focos de relleno alveolar con signos de broncograma aéreo, predominantemente en los segmentos ápico posterior, anterior y lingular superior del lóbulo superior izquierdo. Se asocia a opacidades en vidrio esmerilado circundantes y engrosamiento de las paredes bronquiales. Opacidades pleuroapicales bilaterales. Nódulo pulmonar sólido periférico, mide 10 mm, en el segmento superior del lóbulo inferior izquierdo (serie 1, imagen 142) No se observa derrame pleural ni pericárdico. Corazón de tamaño normal. Ateromatosis cálcica de las arterias coronarias. Grandes vasos mediastínicos de trayecto y calibre normales. No se observan linfonodos mediastínicos mayores 10 mm. Esqueleto torácico sin evidencia lesiones traumáticas ni destructivas. Signos de cirrosis hepática. Bazo aumentado de tamaño, mide 18 mm en su eje longitudinal Prótesis endovascular conocida (TIPS), Moderado líquido peritoneal.
Impresión: Focos de condensación del lóbulo superior izquierdo, asociado a opacidades en vidrio esmerilado y engrosamiento de paredes bronquiales, sugerentes de cuadro inflamatorio-infeccioso. Nódulo pulmonar sólido de aspecto indeterminado. Ateromatosis cálcica de las arterias coronarias. Cirrosis hepática, con signos de hipertensión portal caracterizado por esplenomegalia y moderada ascitis